Hallazgos: Árbol traqueo-bronquial principal permeable. No se observa focos de condensación ni nódulos. Contornos pleurales y pericárdicos sin alteraciones. Corazón de tamaño normal. No se observa derrame pericárdico. Grandes vasos mediastínicos de calibre y trayecto conservados. No se observa linfonodos mediastínicos aumentados de tamaño. Esqueleto torácico sin lesiones traumáticas ni infiltrativas. Pequeña hipodensidad renal izquierda, de aspecto quística.
Impresión diagnóstica: Estudio sin hallazgos patológicos significativos. Pequeña hipodensidad renal izquierda, de aspecto quística.